Descripción de hallazgos: Árbol traqueo-bronquial principal permeable. Pulmones adecuadamente insuflados, sin imágenes de condensación. Vidrio esmerilado parcheado bilateral, perihiliar y periférico, con predominio en el lóbulo medio. Mínimo engrosamiento septal en lóbulos superiores. No se observa nódulos sospechosos. Leve derrame pleural bilateral. Atelectasias subsegmentarias bibasales. Catéter venoso central subclavio izquierdo con su extremo distal insinuado en aurícula derecha. Superficies pleurales y pericardio sin alteraciones. Corazón de tamaño normal. Calcificación de las paredes aorticas, coronarias y en el anillo mitral. Grandes vasos mediastínicos de trayecto y calibre normales. No se observa linfonodos mediastínicos de tamaño mayor a 10 mm. Esqueleto torácico sin lesiones traumáticas ni infiltrativas. Signo de daño hepático crónico. Ascitis leve a moderada. Aumento de la densidad del tejido adiposo subcutáneo de la pared toracoabdominal compatible con edema.
Impresión diagnóstica: Derrame pleural bilateral leve. Vidrio esmerilado bilateral que puede corresponder a edema. Ateromatosis aortica y coronaria.